HALLAZGOS:
Tráquea y bronquios permeables. Han disminuido los focos de condensación de los lóbulos inferiores al comparar con estudio anterior. No han aparecido otros focos de condensación. Enfisema pulmonar y signos de enfermedad intersticial sin variaciones. Pequeños nódulos de 3 mm en el segmento apical del LSD y apicosposterior del LSI sin cambios. Ateromatosis de arterias coronarias. La aorta ascendente mide 34 mm, la descendente 25 mm y la arteria pulmonar principal 25 mm. Corazón de tamaño normal. Pericardio sin alteración. Linfonodo mediastinico calcificado sin significado patológico. Superficies pleurales normales. Quistes hepáticos, el mayor de ellos de 26 mm.

IMPRESIÓN:
§ Disminución de los focos de condensación de los lóbulos superiores. § Enfisema pulmonar y signos de enfermedad pulmonar intersticial sin variaciones. § Ateromatosis de arterias coronarias. § Pequeños nódulos pulmonares sin cambios. § Quistes hepáticos.